Informe de TC de tórax

Hallazgos:
Vía aérea principal permeable, con leve engrosamiento parietal y algunas secreciones en el bronquio fuente derecho. Patrón reticular, engrosamiento septal interlobulillar y aéreas de vidrio esmerilado con distribución parcheada, peribroncovascular y subpleural bilateral, algo mayor en las bases y segmentos anteriores de los lóbulos superiores, asociado a algunas bronquiolectasias por tracción, no se observa panalización. Pequeños focos de condensación nodulares en segmento apicoposterior de LSI. Se identifican algunos nódulos sólidos en el segmento superior del lóbulo inferior derecho de hasta 11 mm (imágenes 142,157 y 165), segmento lateral del lóbulo medio (imagen 143) y segmento basal lateral del LSI. No se identifica derrame pleural ni neumotórax. Corazón de tamaño normal, sin derrame pericárdico. Calcificación de arterias coronarias. Grandes vasos mediastínicos de trayecto y calibre normales. Calcificaciones parietales de la aorta No se observan linfonodos mediastínicos mayores de 10 mm, Esqueleto tóracico sin lesiones óseas traumáticas ni destructivas. Leve dilatación del esófago torácico con contenido hipodenso. Cambios de cirugía gástrica.

Impresión:
Enfermedad pulmonar intersticial difusa con algunos elementos de fibrosis, con patrón indeterminado. Nódulos pulmonares bilaterales de naturaleza indeterminada. Ateromatosis aortocoronaria.